Informe de TC de tórax

Descripción de hallazgos:
Árbol traqueo-bronquial principal permeable. Parénquima pulmonar sin imágenes de condensación ni nódulos de aspecto sospechoso. Corazón de tamaño normal. No se observa derrame pericárdico. Grandes vasos mediastínicos de trayecto y calibre normales Moderado neumomediastino que diseca los distintos planos de partes blandas que rodean los distintos compartimentos mediastínicos, extendiéndose hasta los planos supraclavicular y cervical inferior, así como también al intersticio perihiliar bilateral. No se observan lesiones categóricas de vía aérea ni esófago. No se observan linfonodos mediastínicos aumentados de tamaño. No se observa derrame pleural ni neumotórax. Esqueleto torácico sin lesiones óseas destructivas.

Impresión:
Moderado neumomediastino según lo descrito.